Tomografía computada de tórax

Hallazgos:
Árbol traqueo-bronquial principal permeable. Tubo endotraqueal a 41 mm de la carina. Sonda de alimentación avanzada hasta cavidad gástrica. Han aparecido focos de condensación en ambos lóbulos inferiores asociados a nódulos centrolobulillares que se extienden a la língula, en este último segmento algunos están cavitados. Trazas de enfisema centrolobulillar. Leve derrame pleural bilateral, mayor a derecha. Corazón de tamaño normal. Grandes vasos mediastínicos de calibre conservados. Algunas placas ateromatosas calcificadas aórticas Linfonodo para-traqueal inferior izquierdo aumentado de tamaño hasta 11 mm. Engrosamiento y dilatación del esófago proximal. No se observa lesiones óseas destructivas. Catéter yugular derecho con extremo en vena cava superior. Mínimo enfisema de partes blandas en el sitio de acceso del catéter. Otro catéter central izquierdo también en vena cava superior. Resto del estudio sin variaciones significativas.

Impresión:
Focos de condensación en lóbulos inferiores, asociado a nódulos centrolobulillares que se extienden a la língula, hallazgos en contexto de cuadro inflamatorio - Infeccioso. Leve derrame pleural bilateral, mayor a derecha. Pequeña adenopatía paratraqueal inferior izquierdo Resto del estudio sin cambios.